Tomografía computada de tórax
Descripción de hallazgos: Tráquea y bronquios principales permeables. En el espesor del parénquima pulmonar se identifican múltiples nódulos sólidos. Los dos nódulos de mayor tamaño miden 5 mm, uno localizado en el segmento basal lateral del lóbulo inferior derecho (Imagen 195) y otro en el segmento basal posterior del lóbulo inferior izquierdo. (Imagen 255). Otro nódulo de bordes lisos, que mide 3 mm en el segmento apicoposterior del lóbulo superior izquierdo (Imagen 101)y otro nódulo de similares características de 2 mm en el segmento lateral del lóbulo medio. Bandas atelectásicas subsegmentarias basales. Superficie pleural y pericardio sin alteraciones. Corazón de tamaño conservado. Grandes vasos de trayecto y calibre conservados, con escasa ateromatosis en el arco aórtico. No se observan adenopatías mediastínicas. Cambios degenerativos dorsales.
Impresión diagnóstica: Pequeños nódulos pulmonares de naturaleza indeterminada.